Antecedentes:
Herida toracoabdominal posterior derecha, descartar herida penetrante.

Hallazgos:
Vía aérea principal permeable. Engrosamiento difuso de las paredes bronquiales y algunas secreciones en bronquios subsegmentarios del lóbulo inferior izquierdo. No se observa focos de condensación ni nódulos sospechosos. Atelectasias subsegmentarias y segmentarias en língula y lóbulos inferiores. Derrame pleural laminar izquierdo. No se observa neumotórax. Grandes vasos mediastínicos permeables y de calibre conservado, sin trombos ni lesiones de aspecto traumático. Corazón de tamaño normal, sin derrame pericárdico. No se identifica adenopatías mediastínicas. Esqueleto torácico sin lesiones traumáticas ni infiltrativas.

Impresión diagnóstica:
Atelectasias bilaterales.